TC DE TÓRAX
HALLAZGOS: Árbol tráqueo-bronquial principal permeable. Atelectasia cicatricial del lóbulo superior derecho con reemplazo del parénquima por múltiples bronquiectasias quísticas y varicosas, sin cambios. Opacidad apical izquierda de aspecto cicatricial. Se observan bronquiectasias cilíndricas y varicosas bilaterales, de predominio en los lóbulos inferiores, asociadas a engrosamiento de las paredes bronquiales e impactación mucosa, con signos de leve progresión al comparar con estudio anterior. Se observa mayor dilatación y algunas de las impactaciones mucosas se observan calcificadas. Mosaico de perfusión, de predominio izquierdo, similar al estudio previo. No se observa derrame pleural. Corazón de tamaño normal. No se observa derrame pericárdico. Grandes vasos mediastínicos de trayecto normal. Tronco de la arteria pulmonar de 28 mm de diámetro. No se observa linfonodos mediastínicos aumentados de tamaño. Esqueleto torácico sin lesiones óseas traumáticas ni infiltrativas evidentes.
IMPRESIÓN: Bronquiectasias cilíndricas y varicosas bilaterales, asociado a impactación mucosa, con signos de leve progresión. Signos de bronquiolitis constrictiva, sin cambios significativos. Atelectasia cicatricial del LSD. Se sugiere descartar una infección por Aspergillus.